Descripción de hallazgos:
Vía aérea principal permeable. Nódulos pulmonares centrolobulillares, algunos con morfología de "árbol en brote", asociados a pequeños focos de condensación, distribuidos en todos los lóbulos, predominantemente en los inferiores, particularmente en el segmento basal posterior izquierdo. Banda atelectásica basal izquierda. No se observa derrame pleural ni pericárdico. Corazón de tamaño normal. Grandes vasos mediastínicos permeables y de calibre normal. No se observan linfonodos mayores de 10 mm. No se identifican lesiones óseas de aspecto agresivo.

Impresión diagnóstica:
Bronquiolitis infecciosa bilateral.